TC de tórax

Hallazgos:
Vía aérea central permeable. Se ha resuelto el foco de contusión pulmonar. No se observan imágenes de condensación. Nódulo subsólido del segmento apical del lóbulo superior derecho de 4 mm (imagen 49), sin cambios Superficies pleurales y pericardio sin alteraciones. Corazón de tamaño normal. Calcificaciones en vasos coronales. Grandes vasos mediastínicos de trayecto calibre normal. No se observan adenopatías mediastínicas, hiliares ni axilares. Acuñamiento anterior de los cuerpos vertebrales de T5 a T9, con mayor compromiso y secuela del cuerpo vertebral T8, el que presenta leve retrolistesis y ausencia de consolidación completa de sus fragmentos principales, con formación de algunos puentes óseos. Secuelas de fracturas no consolidadas, con borde esclerótico y no desplazadas, en el aspecto lateral del séptimo y octavo arcos costales izquierdos. En este control se ha hecho evidente una secuela de fractura de del arco posterior de la novena costilla, que muestra algunos puentes óseos incompletos. Secuelas de fracturas de mayor antigüedad y consolidadas en los arcos costales derechos 8º y 9º, sin cambios.

Impresión diagnóstica:
Resolución del foco de contusión pulmonar. Nódulo subsólido apical derecho, sin cambios. Fracturas compresivas con acuñamiento anterior de los cuerpos vertebrales T5-T9, con leve retrolistesis de T8 y sin signos de consolidación. Secuelas de fracturas no consolidadas ni desplazadas del séptimo, octavo y noveno arcos costales izquierdos.